Descripción de hallazgos:
Vía aérea central permeable. Pulmones poco insuflados, atelectasias subsegmentarias en ambas bases pulmonares. Opacidades centrolobulillares agrupadas de configuración en árbol en brote en segmento anterior del lóbulo superior derecho. No hay derrame pleural ni pericárdico. Corazón levemente aumentado de tamaño, calcificación parcial del anillo valvular mitral, moderada calcificación de la válvula aórtica. Calcificación de la pared vascular aórtica y coronaria leve moderada. No hay adenopatías mediastínicas. En el esqueleto torácico no se demostró lesiones destructivas.

Impresión:
Sin evidencia de diseminación intratorácica. Foco de bronquiolitis del lóbulo superior derecho. Ateromatosis aortocoronaria, esclerosis calcificada de la válvula aórtica. Atelectasia bibasal.